TC DE TÓRAX
HALLAZGOS: Tráquea y bronquios permeables y de calibre normal. Parénquima pulmonar de estructura conservada. Superficies pleurales normales. Grandes vasos de configuración y calibre normal. Corazón de tamaño normal. Linfonodos mediastínicos sin alteración. Esófago torácico de calibre y grosor parietal normal. No se observan procesos expansivos ni adenopatías mediastínicas.
IMPRESIÓN: Examen sin hallazgos significativos.